Tomografía computada de tórax
Descripción de hallazgos: Árbol traqueo-bronquial principal permeable. Pulmones adecuadamente insuflados. Numerosos focos de vidrio esmerilado periféricos en todos los lóbulos pulmonares derechos y el lóbulo inferior izquierdo, con predominio hacia las bases y un pequeño foco de condensación en el segmento basal posterior del lóbulo inferior derecho. Superficies pleurales y pericardio sin alteraciones. Corazón de tamaño normal. Grandes vasos mediastínicos de trayecto y calibre normales. No se observan linfonodos mediastínicos aumentados de tamaño. Esqueleto torácico sin lesiones.
Impresión diagnóstica: Hallazgos concordantes con neumonía COVID-19.